Tomografía computada de tórax

Descripción de hallazgos:
Tráquea y bronquios principales permeables. Pulmones bien insuflados, sin focos de condensación. No observo nódulos pulmonares mayores de 4 mm ni signos enfermedad intersticial. Pleura y pericardio sin alteraciones. Corazón de tamaño normal. Linfonodos mediastínicos e hiliares de tamaño normal. Grandes vasos mediastínicos de calibre y trayecto normal. Algunas placas de ateromas calcificadas en cayado aórtico. Sin lesiones óseas destructivas.

Impresión:
Sin hallazgos de significado patológico.